HALLAZGOS:
Vía aérea principal permeable. No se observa focos de condensación ni nódulos pulmonares de carácter sospechoso. Tenues opacidades en vidrio esmerilado peribroncovasculares en la língula y lóbulo inferior izquierdo. Algunos cambios fibróticos periosteofíticos en la base pulmonar derecha. No se observa derrame pleural. Superficie pleural lisa. Grandes vasos mediastínicos permeables y de calibre conservado. Corazón de tamaño normal, no se observa derrame pericárdico. Calcificaciones en arterias coronarias. No se observa adenopatías mediastínicas. Esqueleto torácico sin lesiones destructivas.

IMPRESIÓN:
Tenues opacidades en vidrio esmerilado en el pulmón izquierdo, que pudieran ser de origen inflamatorio. Ateromatosis coronaria.